Tomografía computada de tórax

Hallazgos:
Arbol tráqueo bronquial principal permeable. Pulmones adecuadamente insuflados, no se observan imágenes de condensación. En el pulmón derecho se observa un nódulo de 4 mm, que impresiona adosado a la cisura menor, poligonal, que puede corresponder a un linfonodo (imagen 69). Superficies pleurales y mediastínicos sin alteraciones. Corazón de tamaño normal. Vasos mediastínicos de calibre y trayecto conservados. No se observan linfonodos mediastínicos aumentados de tamaño. Esqueleto torácico sin lesiones.

Impresión:
Examen sin hallazgos de significado patológico.